TC de tórax
Antecedentes: CA páncreas. Control. Se cuenta con tomografía de abril para comparar. Hallazgos Tráquea y bronquios permeables, de calibre normal. Ascenso del hemidiafragma derecho. Atelectasias subsegmentarias bibasales mayor a derecha. Pequeños nódulos pulmonares bilaterales sin cambios al comparar con estudio previo. No se observan otros nódulos. No se observa derrame pleural. Aumento de calibre del tronco de arteria pulmonar, mide de 32 mm. Aorta torácica de trayecto y calibre conservado. Placas de calcio en la pared aórtica. No se observan hallazgos sugerentes de tromboembolismo en este control. Corazón de tamaño normal. No se observan adenopatías hiliares o mediastínicas. Vía venosa con extremo en tronco braquiocefálico. No hay signos de trombosis venosa. Persiste el pequeño foco de esclerosis del cuerpo vertebral de columna dorsal, sospechoso de lesión secundaria.
Impresión diagnóstica: Nódulos pulmonares sin cambios comparar con estudio anterior. Atelectasias bibasales. Foco de esclerosis de cuerpo vertebral dorsal sospechoso de compromiso secundario.